Descripción de hallazgos: Árbol traqueo-bronquial principal permeable con engrosamiento bronquial difuso. Bronquiectasias varicosas en el segmento posterior del lóbulo superior derecho. Opacidad lineal gruesa, alargada, de aspecto cicatricial con bronquiectasias en su espesor en el segmento basal lateral derecho, sin cambios. Enfisema paraseptal leve de predominio apical derecho con trazas de enfisema centrolobulillar. Tenues opacidades centrolobulillares superiores compatibles con bronquiolitis respiratoria. Se ha resuelto los focos de vidrio esmerilado y condensación pulmonar derecha. No han aparecido otras opacidades. Los nódulos descritos en estudio previo (nódulo 3mm en lóbulo superior izquierdo en imagen 98 y nódulo de 4mm en lóbulo superior izquierdo en imagen 47) no han variado de tamaño. No se observa derrame pleural. Pericardio sin alteraciones. Corazón de tamaño normal, se identifica calcificación coronaria. Calcificación en la válvula aórtica. Grandes vasos mediastínicos de trayecto y calibre normales. Calcificación en cayado aórtico. No se observan linfonodos mediastínicos aumentados de tamaño. Linfonodo calcificado de 5mm en zona 4R. En esqueleto torácico se mantienen hallazgos descritos en estudio previo.
Impresión: Resolución de los focos de vidrio esmerilado al comparar con estudio anterior. Enfisema pulmonar. Bronquiectasias derechas. Ateromatosis aortocoronaria.